TC de tórax
Hallazgos: Árbol traqueobronquial principal permeable. Pulmonares sin imágenes de condensación. Patrón nodular pulmonar de distribución al azar bilateral, que miden entre 2 y 12 mm, el mayor en el segmento lingular. Engrosamiento septal en el lobulo superior derecho y lóbulos inferiores. Ascenso del hemidiafragma derecho, con atelectasia parcial del lóbulo medio y lóbulo inferior derecho. Derrame pleural bilateral, laminar a derecha y leve a izquierda. Pericardio sin alteraciones. Corazón de tamaño normal. Grandes vasos de calibre y calibre normal. Adenopatías paratraqueales superiores e inferiores hasta 14 mm. Adenopatías hiliares bilaterales de hasta 18 mm, hipodensas. Esqueleto torácico sin lesiones traumáticas ni infiltrativas. Pequeño nódulo hipodenso tiroideo derecho de 5 mm.
Impresión: Nódulos pulmonares bilaterales compatibles con implantes secundarios. Derrame pleural bilateral, mayor a izquierda. Adenopatías mediastinicas e hiliares bilaterales.